Tomografía computada de tórax
Descripción de hallazgos: Ha disminuido el derrame pleural bilateral. También ha disminuido el compromiso pulmonar en vidrio esmerilado y las densidades de ocupación del espacio alveolar. Persisten algunas imágenes de atelectasia pasiva en los lóbulos inferiores en relación al derrame pleural y escasos septos engrosados en las bases. El árbol traqueo bronquial principal se observa permeable. Cámaras cardiacas sin alteraciones.